INFORME DE TC DE TÓRAX

HALLAZGOS:
Se obtuvo buena representación del tronco y las ramas de la arteria pulmonar. No se observan defectos de llenado sugerentes de trombos. Calibre del tronco de la arteria pulmonar alcanza 2,7 cm. La relación entre el diámetro del ventrículo derecho y el ventrículo izquierdo es menor a 1. No se observa derrame pericárdico ni derrame pleural. Foco de condensación en lóbulo inferior izquierdo. El calibre de las arterias bronquiales se encuentra dentro de lo normal. Ateromatosis calcica de aorta descendente.

IMPRESIÓN:
Examen negativo para TEP. Condensación del lóbulo inferior izquierdo.